Descripción de hallazgos:
Tráquea y bronquios fuentes permeables, con secreciones en el lumen. Ocupación completa con contenido hipodenso de bronquios segmentarios y subsegmentarios de los lóbulos inferiores. Engrosamiento difuso de paredes bronquiales. Enfisema paraseptal sustancial y centrolobulillar leve. No se observa focos de condensación. Opacidades en vidrio esmerilado y reticulares bilaterales periféricas de predominio basal, asociadas a bronquiolectasias por tracción, sin panalización. Se han resuelto casi completamente los focos de vidrio esmerilado peribroncovasculares bilaterales. Ha aparecido un nódulo dentro de un espacio quístico en el segmento apical del lóbulo superior derecho de 6 mm. Nódulos pulmonares sólidos bilaterales distribución aleatoria, de distintos tamaños, de hasta 7 mm, todos más pequeños o no presentes en examen previo. Se ha resuelto el derrame pleural. Linfonodos mediastínicos de tamaño normal. Adenopatías retropectorales izquierdas de hasta 18 mm e intercostal posterior izquierda de 13 mm, no presentes en estudio previo. Otras pequeñas adenopatías intercostales a derecha. Pequeñas adenopatías hiliares derechas de hasta 8 mm. Grandes vasos mediastínicos permeables. Placas de ateroma parcialmente calcificadas parietales aórticas y en troncos supraaórticos. Corazón de tamaño normal. No se observa derrame pericárdico. Calcificaciones en arterias coronarias. La lesión osteolítica con componente partes blandas del cuarto arco costal anterior izquierdo ha aumentado de 55 a 65 mm. Lesiones escleróticas en cuerpos vertebrales dorsales, con fractura del séptimo cuerpo, sin cambios. Secuelas de fracturas costales anteriores bilaterales. Reservorio de quimioterapia pectoral derecho, con catéter yugular derecho con extremo distal en vena cava superior. Enfisema partes blandas asociado en relación al reservorio.

Impresión diagnóstica:
Aumento de tamaño de la lesión costal izquierda. Nódulos pulmonares bilaterales sugerentes de implantes secundarios, todos de mayor tamaño. Adenopatías retropectorales izquierdas e intercostales bilaterales. Resolución de los focos de vidrio esmerilado y del derrame pleural. Enfisema y signos de enfermedad pulmonar difusa con elementos de fibrosis. Ateromatosis aortocoronaria.